TC de tórax

Hallazgos:
Adecuado contraste de la arteria pulmonar y sus ramas. No se observa defectos de llene sugerentes de trombos. Tronco arterial pulmonar de calibre normal. Corazón de tamaño normal. No se observa derrame pericárdico. Aorta torácica permeable de calibre normal. No se observa adenopatías ni derrame pleural. Vía aérea principal permeable. No se observa focos de condensación ni nódulos pulmonares de morfología sospechosa. Cisura de la vena ácigos como variante anatómica. Esqueleto torácico sin lesiones destructivas.

Impresión diagnóstica:
Sin evidencias de tromboembolismo pulmonar.